INFORME DE TC DE TÓRAX
HALLAZGOS: Vía aérea principal permeable. Impactaciones mucosas en la vía aérea periférica. No se observa focos de condensación ni nódulos pulmonares mayores de 4 mm. Pequeñas bronquiolectasias focales periféricas en el segmento apical del lóbulo superior derecho, inespecíficas. No se observa derrame pleural. Grandes vasos del mediastino permeables y de calibre conservado. Corazón de tamaño normal. Linfonodos mediastínicos de tamaño normal. No se observa adenopatías hiliares ni axilares. Linfonodo cervical inferior izquierdo de 11 mm. Esqueleto torácico sin lesiones destructivas.
IMPRESIÓN: Sin evidencias de diseminación secundaria. Linfonodo cervical inferior izquierdo levemente aumentado de tamaño, inespecífico.